Tomografía computada de tórax
Hallazgos: Examen técnicamente adecuado, con buena opacificación de la arteria pulmonar y sus ramas. Persisten los defectos de llene compatibles con trombos en las arterias de los segmentos anterior, posterior y apical del LSD, así como los ubicados en las ramas arteriales de los segmentos medial y lateral del LM y en la língula. No han aparecido nuevos defectos de llene. Cámaras cardiacas de tamaño conservado, con relación VD/VI < 1. Pericardio fino. Tronco de la arteria pulmonar de calibre conservado, mide 24 mm. Aorta torácica de calibre normal y permeable, con algunas placas ateromatosas calcificadas en el arco. Placas calcificadas en vasos coronarios. No se observa adenopatías mediastínicas ni hiliares. Árbol traqueo-bronquial principal permeable, cánula de traqueotomía con extremo distal a 38 mm de la carina. Escasas secreciones traqueales. Disminución del derrame pleural bilateral, actualmente de leve cuantía a derecha y resolución prácticamente completa del derrame pleural izquierdo. Reexpansión casi completa ambos campos pulmonares, persistiendo atelectasia subsegmentaria basal posterior derecha. Persisten sin cambios significativas las opacidades en vidrio esmerilado parchadas bilaterales, algo mayores en el lóbulos superior y con un tenue foco más definido en el lóbulo medio Esqueleto torácico sin lesiones agresivas evidentes. Marcapasos en hemitórax anterior izquierdo y electrodos sin cambios. Catéter venoso central derecho con extremo distal insinuado en aurícula derecha y catéter izquierdo en tronco venoso braquiocefálico derecho, ambos sin cambios de posición. Sonda enteral avanzada a estómago.
Impresión diagnóstica: Control de tromboembolismo pulmonar segmentario bilateral de similar extensión y sin signos de sobrecarga ventricular derecha. Disminución del derrame pleural bilateral, actualmente sólo leve a derecha. Tenues opacidades en vidrio esmerilado bilaterales sin cambios significativos, de posible origen inflamatorio.